Informe de TC de tórax

Hallazgos:
Pulmones hipoinsuflados. Traquea y bronquios principales permeables, con algunas secreciones. Cisura ácigos accesoria. Engrosamiento septal liso difuso y del intersticio axial bilateral, asociado algunas áreas en vidrio esmerilado. Moderado derrame pleural bilateral con densidad de líquido, el izquierdo con un componente hiperdenso hacia posterior, asociado a atelectasias pasivas parciales de los lóbulos inferiores. Corazón de tamaño normal. Derrame pericárdico moderado hiperdenso. Válvula aórtica protésica. Grandes vasos mediastínicos de calibre conservado. Vena cava superior izquierda persistente. No se visualiza vena innominada en este estudio no contrastado. Vena cava superior derecha presente. El tronco de la arteria pulmonar mide 22 mm. Placas de ateroma calcificadas en aorta torácica, ramas supraaórticas y arterias coronarias. Aumento de tamaño de linfonodos cervicales inferiores, paraaórticos, paratraqueales superiores e inferiores derechos, subaórticos y subcarinales hasta 11 mm. Esternotomía con suturas continuas e indemnes. Dispositivo marcapaso ubicado en región pectoral izquierda, que produce artefacto por endurecimiento del haz, lo que degrada la calidad de la imagen. Cables ingresando por vena subclavia izquierda, con trayecto a través de vena cava superior izquierda persistente y seno coronario, con extremos en aurícula y ventrículo derechos. Leve a moderada cantidad de líquido en mediastino anterior hiperdenso, asociado a aumento de densidad del tejido adiposo. No se identifica lesiones óseas destructivas. No se visualiza el lóbulo tiroideo izquierdo. Electrodos epicárdicos. Mínimo enfisema de partes blandas de la pared torácica izquierda.

Impresión:
Signos de edema intersticial pulmonar. Moderado derrame pleural bilateral, con leve componente hemático a izquierda. Atelectasia parcial de lóbulos inferiores. Cambios de aspecto postiquirúrgico en mediastino anterior. Moderado derrame pericárdico, con contenido hemático, posiblemente postquirúrgico. Linfonodos mediastínicos levemente aumentados de tamaño. Vena cava superior izquierda persistente. Ateromatosis aortocoronaria y de troncos supraaórticos.